TC de tórax

Hallazgos:
Vía aérea central permeable. Bronquiectasia cilíndrica de segmento lingular inferior, asociado a atrapamiento aéreo. Tenues opacidades centrolobulillares en lóbulo superior izquierdo. No hay imágenes de condensación o nódulos pulmonares. Nódulos de 5 mm en lóbulo inferior derecho (imagen 270, 274) con características de posible linfonodo. Trazas de enfisema. Calcificación ateromatosa leve del arco aórtico. El esófago torácico presenta una imagen sugerente de divertículo anterolateral derecho en región subcarinal, sin observarse adenopatías o masas adyacentes.

Impresión diagnóstica:
Mínimo enfisema pulmonar. Nódulos pulmonares en lóbulo inferior derecho de naturaleza indeterminada. Atrapamiento aéreo focal de la língula, asociado a bronquiectasias. Imagen sugerente de divertículo esofágico no complicado.